Hallazgos: Examen técnicamente adecuado con buena opacificacion de la arteria pulmonar y sus ramas No se observan defectos de llene del árbol arterial pulmonar compatibles con trombos Tronco de la arteria pulmonar de 29 mm de diámetro Cámaras cardiacas de tamaño conservado , con relación de VD-VI menor a 1 Grandes vasos mediastinicos sin alteraciones. Aorta ascendente mide 34 mm y la descendente 23 mm. con algunas placas de ateromas parietales aórticas y en troncos supraaórticos. Como variante anatómica se aprecia el origen de la arteria vertebral izquierda en el arco aortico. Linfonodos mediastínicos de tamaño normal, se identifican calcificados subcarinal y subaortico. Superficie pleural sin alteraciones No hay derrame pleural Tráquea y bronquios principales permeables. Engrosamiento de las paredes bronquiales bilateral. No se observa imágenes de condensación. Opacidades parenquimatosas de aspecto cicatricial de predominio en los lóbulos superiores y algunos nódulos pulmonares bilaterales, sin variaciones de tamaño respecto a examen previo.. Escasas imágenes de enfisema centrolobulillar bilateral. Nódulos tiroídeos calcificados en bilaterales, sin cambios
Impresión: Examen sin evidencias de tromboembolisto pulmonar agudo o cronico Nódulos y opacidades nodulares pulmonares bilaterales sin cambios. Ateromatosis cálcica aórtica. Nódulos tiroídeos calcificados bilaterales.